TC de tórax
Descripción de hallazgos: Árbol traqueo-bronquial principal permeable. No se observan imágenes de condensación ni nódulos. Superficies pleurales y pericardio sin alteraciones. Corazón de tamaño normal. Grandes vasos mediastínicos de trayecto y calibre normales. Leve dilatación de arteria bronquial derecha, mide 2 mm de diámetro, sin evidencias de sangrado activo. No se observan linfonodos mediastínicos aumentados de tamaño. Calcificaciones hiliares derechas. Tiroides de tamaño normal. Esqueleto torácico sin lesiones traumáticas ni infiltrativas evidentes.
Impresión diagnóstica: Leve dilatación de arteria bronquial derecha, sin evidencias de sangrado activo.